TC de tórax
Descripción de hallazgos: Adecuada opacificación de arterias pulmonares. Se identifican defectos intraluminales sugerentes de tromboembolismo pulmonar a nivel de ramas segmentarias anteriores del lóbulo superior derecho. Árbol tráqueo-bronquial principal permeable. Pulmones bien insuflados, sin sombras de condensación. Pequeñas formaciones quísticas aéreas periféricas en segmento superior del lóbulo inferior derecho y posterior del lóbulo superior derecho. Micronódulos centrolobulillares en ambos vértices pulmonares. No se observa derrame pleural. No se observa linfonodos mediastínicos aumentados de tamaño. Grandes vasos mediastínicos de trayecto y calibre normal. Tronco de arteria pulmonar dentro de límites normales Corazón de tamaño normal, con adecuada relación entre sus cámaras.
Impresión: TEP segmentario anterior en lóbulo superior derecho Pequeños focos de fibrosis pulmonar a derecha. Micronódulos centrolobulillares en ambos vértices pulmonares que podrían corresponder a una bronquiolitis respiratoria asociada el consumo de tabaco (RB-ILD) o a una neumonitis por hipersensibilidad en fase aguda. Se sugiere correlacionar con antecedentes